Tomografía computada de tórax
Hallazgos: Examen técnicamente adecuado, con buena opacificación de la arteria pulmonar y sus ramas. No se observan defectos de llene en la arteria pulmonar, sus ramas principales, lobares ni segmentarias. Tronco de la arteria pulmonar de 19 mm de diámetro. Resto de los grandes vasos mediastínicos sin alteraciones. Corazón sin cambios leves de tamaño respecto estudio previo. No se observan signos de sobrecarga de las cámaras cardíacas derechas. No se observan linfonodos mediastínicos aumentados de tamaño. Superficies pleurales y pericardio sin alteraciones. Árbol traqueo-bronquial principal permeable. Pulmones adecuadamente insuflados, sin imágenes de condensación ni nódulos sospechosos. Atelectasia subsegmentaria basal posterior izquierda. Esqueleto torácico sin lesiones. Catéter venoso central de inserción periférica y catéter reservorio con extremos distales en unión cavo atrial. Leve aumento de tamaño difuso de la glándula tiroides.
Impresión: Examen sin evidencias de tromboembolismo pulmonar. Bocio difuso.